TC de tórax
Hallazgos: Adecuado contraste de arteria pulmonar y ramas principales. No se observan defectos de llene sugerentes de trombos. Tronco de la arteria pulmonar de calibre normal. Corazón de tamaño conservado, con una relación VD-VI menor de 1. Aorta torácica de calibre normal. Linfonodos mediastínicos de tamaño normal. Vía aérea principal permeable. No se observan focos de condensación. No se observa derrame pleural ni neumotórax.
Impresión: Examen sin evidencias de tromboembolismo pulmonar.